HALLAZGOS:
Árbol tráqueo-bronquial principal permeable. Grandes vasos mediastínicos de trayecto y calibre normal. Pulmones bien insuflados. Nódulo de 3 mm en segmento superior de LII. Nódulo calcificado de 3 mm en segmento basal lateral de LII, de aspecto benigno. Derrame pleural moderado a derecha, asociado a atelectasia pasiva de LID. Atelectasia subsegmentaria en lóbulo medio. No se observa linfonodos mediastínicos aumentados de tamaño. Corazón de tamaño normal.

IMPRESIÓN:
Derrame pleural moderado, asociado a atelectasia de LID. Nódulo pulmonar de naturaleza indeterminada.